Descripción de hallazgos: Vía aérea principal permeable. No se observan imágenes de condensación ni nódulos pulmonares sospechosos. Superficies pleurales y pericardio sin alteraciones. Grandes vasos mediastínicos de calibre y trayecto normales. Corazón de tamaño normal. No se observan linfonodos mediastínicos aumentados de tamaño. Esqueleto torácico sin lesiones de aspecto traumático ni infiltrativo. Lesión focal hepática hipervascular en el segmento VII de 40 x 30 mm, sin cambios de tamaño, tampoco hay variaciones significativas en la lesión quística del segmento II.
Impresión: Examen sin signos de diseminación intratorácica de su primario conocido. Lesiones focales hepáticas sin cambios significativos.